Tomografía computada de tórax
Descripción de hallazgos: Examen técnicamente adecuado, con buena opacificación de la arteria pulmonar y sus ramas. No se observan defectos de llene en el árbol arterial pulmonar compatible con trombos. Tronco arteria pulmonar mide 26 mm, sin cambios. Cámaras cardíacas de tamaño conservado, con relación VD/VI < 1. Calcificaciones en plano valvular mitral. No se ha agregado derrame pericárdico. Dilatación de la aorta ascendente, mide 40 mm de diámetro, sin variación. Resto de los grandes vasos mediastínicos permeables y de calibre normal. Catéteres venosos yugular y de inserción periférica derechos, con extremos distales en unión cavo-atrial. No han aparecido adenopatías mediastínicas. Ha aparecido derrame pleural leve a izquierda y laminar a derecha. Árbol traqueo-bronquial principal permeable. Tubo traqueal a 36 mm de la carina. Significativa progresión del compromiso parenquimatoso pulmonar, con mayor extensión de las opacidades en vidrio esmerilado y mayor extensión y densidad de las condensaciones periféricas que comprometen gran parte del LID y casi completamente el LII, además de segmentos posteriores de lóbulos superiores, asociadas a dilataciones bronquiolares. Además han aparecido condensaciones parcheadas de menor tamaño peribroncovasculares en lóbulos inferiores, língula y LM. Enfisema paraseptal leve y trazas de centroacinar. Han aparecido espacios quísticos aéreos subpleurales con finos tabiques, adyacentes a la unión pleural anterior de hasta 45 mm, no visualizados en estudio previo, sugerente de barotrauma. Sonda enteral con extremo distal en cuerpo gástrico. No se observa lesiones óseas de aspecto agresivo.
Impresión: Sin evidencia de tromboembolismo pulmonar. Significativa progresión del compromiso parenquimatoso pulmonar, con mayor extensión del vidrio esmerilado y las condensaciones, estas últimas afectando gran parte de los lóbulos inferiores. Aparición de lesiones quísticas tabicadas adyacentes a la unión pleural anterior, sugerente de barotrauma. Derrame pleural leve a izquierda y laminar a derecha. Resto sin cambios significativos.